INFORME DE TC DE TÓRAX

ANTECEDENTES:
Preoperatorio cirugía cardíaca, válvula aórtica bicúspide.

HALLAZGOS:
Vía aérea principal permeable. No se observa focos de condensación. Engrosamiento septal liso pulmonar bilateral y del intersticio axial asociado algunas opacidades en vidrio esmerilado de distribución parcheada. No se observa nódulos de carácter sospechoso. Leve derrame pleural bilateral mayor a derecha. Corazón aumentado de tamaño. Leve cantidad líquido pericárdico. Extensas calcificaciones en el plano valvular aórtico, con un índice de calcio de 11.249,2 UA. El tronco arterial pulmonar mide 33 mm. No se observa placas de ateroma calcificadas en la aorta ascendente tubular. Linfonodos mediastínicos paratraqueales superiores e inferiores derechos, subcarinales y paraaórticos aumentados de tamaño hasta 14 mm. Calcificaciones pequeñas en el plano dermo-epidérmico de la pared torácica anterior en la línea media, inespecíficas. No se observa lesiones óseas infiltrativas.

IMPRESIÓN:
Signos de valvulopatía aórtica. Hallazgos compatibles con edema pulmonar. Dilatación del tronco de la arteria pulmonar. Cardiomegalia. Adenopatías mediastínicas.